Descripción de hallazgos: No se observan defectos de llene en el árbol arterial pulmonar compatibles con trombos. Tronco de la arteria pulmonar de 25 mm de diámetro. Cámaras cardiacas de tamaño conservado, con relación VD/VI < 1. Grandes vasos mediastínicos sin alteraciones. Ateromatosis calcificada en el arco aórtico. Adenopatia mediastínica posterior a la vena cava superior de 21 mm sin compresión significativa de grandes vasos. Superficies pleurales y pericardio sin alteraciones. Árbol traqueo-bronquial principal permeable. Pulmones adecuadamente insuflados. Opacidades irregulares en el lóbulo superior derecho de aspecto cicatricial e imagen nodular en vidrio esmerilado de 8 mm inespecífica, asociados a enfisema paraseptal y centrolobulillar en lóbulos superiores y de predominio derecho. Escasas atelectasias subsegmentarias a derecha. Esqueleto torácico sin lesiones.
Impresión diagnóstica: Examen sin evidencias de tromboembolismo pulmonar. Adenopatia mediastínica derecha, inespecífica. Enfisema paraseptal y centrolobulillar de lóbulos superiores. Opacidades irregulares periféricas LSD de aspecto cicatricial. Nódulo LSD en vidrio esmerilado de aspecto inespecífico.